Tomografía computada de tórax

Hallazgos:
Tráquea y bronquios permeables. Los pequeños nódulos pulmonares visualizados en estudio anterior no presentan cambios de morfología ni tamaño. No han aparecido otros nódulos. Cambios cicatriciales en el lóbulo superior izquierdo sin cambios. Enfisema pulmonar. No se observa derrame pleural. Corazón y grandes vasos sin variaciones. No se observan adenopatías hiliares o mediastínicas. Vía venosa con extremo en vena cava superior.

Impresión:
Pequeños nódulos pulmonares sin cambios al comparar con estudio anterior. Resto del estudio también sin variaciones.